Tomografía computada de tórax

Descripción de hallazgos:
Examen técnicamente limitado por artefactos de movimiento respiratorio. Árbol tráqueo-bronquial principal permeable, con mucosidades parietales. Grandes vasos mediastínicos de trayecto y calibre normal. Calcificaciones parietales en el cayado, aorta descendente y vasos supra aórticos. Condensaciones mal definidas en los segmentos basales del lóbulo inferior derecho, asociadas a atelectasias segmentarias basales posterior y lateral. Atelectasias subsegmentarias basales a izquierda. Pequeño nódulo sólido de 5 mm, en el segmento basal lateral del lóbulo inferior izquierdo, sin cambios de de tomografía de año 2014 (imagen 217). No se observa derrame pleural. Linfonodos mediastínicos aumentados de tamaño paratraqueales y subcarinales de hasta 9 mm no confluentes, posiblemente reactivos. Corazón de tamaño normal. Calcificaciones en las arterias coronarias. Microliatiais vesicular. Interposición de parte del colon transverso y asas de instestino delgado en el espacio subfrénico anterolateral derecho.

Impresión diagnóstica:
Condensaciones en los segmentos basales del lóbulo inferior derecho, que pueden estar en un contexto infeccioso, adenopatía mediastínica posiblemente reactivas. Atelectasias segmentarias basales posterior y lateral derechas y subsegmentarias basales a izquierda. Calcificaciones parietales aorticas, de vasos supraaorticos y de arterias coronarias. Microliatiasis vesicular.